TC DE TÓRAX
HALLAZGOS: Examen con buena opacificación de la arteria pulmonar y sus ramas. No se observan defectos de llene en el árbol arterial pulmonar compatibles con trombos. Tronco de la arteria pulmonar de 23 mm de diámetro. Resto de los grandes vasos mediastínicos de trayecto y calibre normales. Cámaras cardiacas de tamaño conservado, con relación VD/VI < 1. Sin derrame pericárdico. No se observan adenopatías mediastínicas. Vía aérea central permeable. Pulmones adecuadamente insuflados. Foco de condensación en ambos lóbulos inferiores de predominio basal posterior asociado a vidrio esmerilado difuso con áreas parcheadas de mayor densidad parcheado en todos los lóbulos pulmonares, también de predominio periférico lóbulos inferiores y bandas parenquimatosas. No identifico nódulos de aspecto sospechoso. Trazas de enfisema centroacinar. No se identifica derrame pleural ni neumotórax. Esqueleto torácico sin lesiones óseas de aspecto agresivo. Bazo aumentado de tamaño, mide menos 156 mm en el eje axial.
IMPRESIÓN DIAGNÓSTICA: Examen sin evidencia de tromboembolismo pulmonar. Extenso vidrio esmerilado difuso inespecífico asociado a neumonía multifocal, considerar en el diagnóstico diferencial COVID-19. Trazas enfisema centroacinar. Esplenomegalia.